Hallazgos:
Árbol traqueobronquial principal permeable. Parénquima pulmonar disminuido de volumen, presenta alteración difusa de la arquitectura caracterizado por opacidad reticular, algunos quistes aislados, y aumento de la densidad en vidrio esmerilado, sin panalización. Las alteraciones se distribuyen preferentemente en la la periferia de los campos pulmonares, con similar compromiso de lóbulos superiores e inferiores. Nódulo cisural derecho de 5 mm (imagen 117). No observo imagen de consolidación. Corazón de tamaño normal, grandes vasos del mediastino de calibre conservado, moderada calcificación aórtica y leve calcificación coronaria. No hay linfoadenopatías mediastínicas. Pequeña hernia hiatal por deslizamiento.

Impresión:
Enfermedad pulmonar difusa fibrosa de patrón no consistente con UIP. Ateromatosis aórtica. Nódulo pulmonar con características de linfonodo.